TC DE TÓRAX

DESCRIPCIÓN DE HALLAZGOS:
Aorta torácica de calibre y trayecto conservados en todos sus segmentos. Mide aproximadamente 28 x 20mm en anillo, 35 mm en porción sinusal, 29 mm en unión sino-tubular, 33 mm en aorta ascendente proximal y en arco, 27,5 mm en istmo y 25 mm en aorta descendente supradiafragmática previo al sitio de oclusión distal al origen de ambas arterias renales. Placas hipodensas parcialmente calcificadas en aorta y vasos supra-aórticos. Arterias subclavias permeables y de calibre conservado. By-pass subclavio femoral ocluido desde de su origen. Tronco de la arteria pulmonar de 25 mm de diámetro. Corazón de tamaño normal. Calcificaciones en arterias coronarias y en plano valvular aórtico. No se observan linfonodos mediastínicos mayores de 10mm. Superficies pleurales y pericardio sin alteraciones. Árbol traqueo-bronquial principal permeable. Pequeño divertículo traqueal posterolateral derecho. Secreciones en bronquio fuente izquierdo. Pulmones sin imágenes de condensación ni nódulos sospechosos. Finas atelectasias bibasales. Enfisema paraseptal y centroacinar de predominio en lóbulos superiores. Bronquiectasia aislada en el lóbulo superior izquierdo. Esqueleto torácico sin lesiones infiltrativas evidentes.

IMPRESIÓN DIAGNÓSTICA:
Oclusión de la aorta infrarrenal, de aspecto crónico. Oclusión del bypass subclavio - bifemoral, de aspecto crónico. Ateromatosis aorto-coronaria y de vasos supra-aórticos. Enfisema pulmonar.